Informe de TC de tórax
Hallazgos: Examen técnicamente adecuado, con buena opacificación de la arteria pulmonar y sus ramas. No se observa defectos de llene sugerentes de trombos. Tronco de la arteria mide 31 mm de diámetro, sin cambios. Dilatación biventricular, con relación VD/VI = a 1. No se observa derrame pericárdico. Calcificación del plano valvular mitral. Severo derrame pleural derecho, de mayor cuantía respecto a estudio previo y con aparición de loculaciones de convexidad anterior, indicando organización. Leve derrame pleural izquierdo, de menor cuantía. No se han agregado adenopatías mesentéricas. Adenopatías axilares de menor tamaño, la mayor izquierda mide 12 mm (previo 17 mm). Vía aérea central permeable. Disminución de las opacidades en vidrio esmerilado, actualmente predominando pequeños focos de condensación parcheados periféricos y peribroncovasculares, varios en nuevas localizaciones, destacando uno de mayor tamaño en el segmento anterior del LSI que se asocia a bronquielectasias. Atelectasias pasivas parcial del segmento posterior del LSI y completa del LID. Mayor reexpansión del LII. Catéter del reservorio pectoral izquierdo y vía venosa central derecha con extremos distales en unión cavo-atrial, sin cambios. Signos de daño hepático, con moderada ascitis y esplenomegalia, sin cambios. Cambios postquirúrgicos de gastrectomía. No se han agregado lesiones óseas de aspecto agresivo.
Impresión: Sin evidencia de tromboembolismo pulmonar. Dilatación biventricular, con signos de sobrecarga derecha. Aumento del derrame pleural derecho, actualmente severo y con signos de organización. Leve derrame pleural izquierdo, de leve menor cuantía. Atelectasia completa del LID y parcial del LSD. Disminución del componente en vidrio esmerilado y aparición de nuevos focos de condensación parcheados, con algunos signos de organización. Disminución de tamaño de las adenopatías axilares. Resto sin cambios significativos.